Tomografía computada de tórax
Hallazgos: Al comparar con estudio anterior ha aumentado el reticulado y los signos de fibrosis principalmente en la base del hemitórax izquierdo. No se observan focos de condensación ni panalización. Nódulos pulmonares en el lóbulo inferior derecho y lóbulo medio sin cambios (5 y 3 mm). No se observa derrame pleural. Grandes vasos de trayecto y calibre conservado. Ateroesclerosis aórtica y de arterias coronarias. Corazón de tamaño normal. Vía venosa con extremo en aurícula derecha. Linfonodos hiliares y mediastínicos normales.
Impresión: Enfermedad pulmonar intersticial fibrosa con signos de progresión al comparar con estudio previo.